TC de tórax

Hallazgos:
Árbol traqueo-bronquial principal permeable. Pulmones sin imágenes de condensación. No se observa nódulos pulmonares sospechosos. Mínimo engrosamiento pleuropulmonar apical bilateral. Superficies pleurales y pericárdica sin alteraciones. Corazón de tamaño normal. Grandes vasos mediastínicos de trayecto y calibre normales. Ateromatosis parcialmente calcificada en aorta, troncos supraaórticos y arterias coronarias. No se observa linfonodos mediastínicos aumentados de tamaño. Esqueleto torácico sin lesiones destructivas ni infiltrativas evidentes. Disminución de altura leve anterior de cuerpos vertebrales dorsales medios. Aumento de tamaño del lóbulo tiroideo derecho , con múltiples nódulos hipodensos, con algunas calcificaciones. No se observa el lóbulo tiroideo izquierdo.

Impresión:
Ateromatosis aortocoronaria y de troncos supraaórticos. Signos de tiroidectomía parcial izquierda. Nódulos tiroideos derechos.